Hallazgos:
Vía aérea principal permeable. No se observa imágenes de condensación ni nódulos sospechosos. Pequeñas imágenes nodulares calcificadas basales derechas y en lóbulo medio, benignas. Corazón de tamaño normal. Pericardio y superficie pleural sin alteraciones. Grandes vasos mediastínicos de calibre y trayecto normales. Escasas placas ateromatosas en aorta descendente. No se observa adenopatías mediastínicas. En el lecho tiroideo a derecha se observa un nódulo bien delimitado de 12 mm en el eje mayor con densidad partes blandas (imagen 42, serie 2) Tenue aumento de densidad de morfología triangular en mediastino anterior, que impresiona corresponder a remanente de tejido tímico. Esqueleto torácico sin lesiones destructivas ni infiltrativas evidentes.

Impresión:
Nódulo con densidad de partes blandas cervical inferior derecho en el lecho tiroideo, puede corresponder a adenopatía. Sin evidencia de diseminación torácica. Ateromatosis aórtica.